Descripción de hallazgos: Situs solitus atrial, bronquial y visceral. Conexiones atrio ventriculares y ventrículo arteriales concordantes. Tronco de la arteria pulmonar mide 39 mm. de diámetro. Ramas pulmonares simétricas, sin estenosis centrales ni periféricas, ramas intrapulmonares confluentes. No se observan defectos de llene en el árbol arterial pulmonar compatibles con trombos. El VI tiene un diámetro diastólico de 49 mm, diámetro sistólico de 31 mm, su volumen de fin de diástole de 147 ml, volumen de fin de sístole 61 ml, gasto cardíaco 6 l/min. VD tiene un diámetro diastólico de 53 mm, diámetro sistólico de 36 mm, presenta mínima hipertrofia, y su motilidad segmentaria y acortamiento longitudinal son normales, en la gasto cardíaco del VD es de 14,32 l/min (Qp/Qs calculado de 2,33). Comunicación interauricular alta, tipo seno venoso superior de 10 por 14 mm de diámetro, asociado a drenaje venoso anómalo de venas pulmonares media y superior derecha a vena cava superior. La conexion de la vena cava inferior y del seno coronario a aurícula derecha son normales. No se observan otros defectos del septo interauricular. Las venas pulmonares inferiores y superior izquierda, se ven conectadas en forma habitual hacia la aurícula izquierda. Válvula aórtica tricúspide, raíz aórtica de calibre normal (38 mm. ) Arterias coronarias origen convencional sin anomalías del trayecto. Arco aórtico izquierda con origen conjunto de arteria innominada y carótida izquierda. Leve ateroma aórtico. No hay ductus permeable, ni colaterales mayores sistémico pulmonares. No se observan linfonodos mediastínicos aumentados de tamaño. Superficies pleurales y pericardio sin alteraciones. Esqueleto torácico sin lesiones traumáticas ni infiltrativas evidentes.
Impresión: CIA tipo seno venoso superior asociado a drenaje venoso anómalo pulmonar parcial de vena pulmonar superior y media derechas. VD dilatado, levemente hipertrófico, con función sistólica normal Qp/Qs calculado de 2,33. Dilatación de tronco y ramas principales de arteria pulmonar.